TC de tórax
Descripción de hallazgos: Arbol traqueobronquial principal de calibre conservado y permeable. Foco de condensación a nivel del segmento apical y posterior del lóbulo superior derecho, en el lóbulo medio y en ambos segmentos basales de los lóbulos inferiores. Lo anterior se asocia a algunos pequeños nódulos centrolobulillares con un tenue halo en vidrio esmerilado que también predominan en los segmentos basales de ambos lóbulos inferiores. Existe un derrame pleural de moderada cuantía a derecha, no se identifican en él tabicaciones ni signos de loculación. No se identifica neumotórax. Aorta torácica de calibre conservado con algunas calcificaciones parietales. Tronco de arteria pulmonar de hasta 31 mm. Corazón aumentado de tamaño sin derrame pericárdico con calcificaciones en arterias coronarias. Múltiples adenopatías mediastínicas en espacio prevascular, preatraqueales paratraqueales, ventana aortopulmonar y subcarinales, las más grandes de hasta 12 mm.
Impresión: Derrame pleural de moderada cuantía a derecha sin signos de loculación. Focos de condensación bilaterales, compatible con neumonia multifocal. Por su distribución predominante en lobulos inferiores puede corresponder a neumonia por aspiración. Ateromatosis cálcica aórtica. Signos de hipertensión pulmonar. Numerosas adenopatías mediastínicas ¿desorden linfoproliferativo?